Hallazgos: Árbol traqueobronquial principal permeable. Múltiples focos en vidrio esmerilado parcheados de distribución periférica, asociadas a patrón en "empedrado", que comprometen todos los lóbulos pulmonares, de predominio en lóbulos inferiores. No se observan nódulos pulmonares de aspecto sospechoso. Superficies pleurales y pericardio sin alteraciones. Corazón de tamaño normal. Ateromatosis coronaria. Grandes vasos mediastínicos de trayecto de calibre normal. No se identifican linfonodos mediastínicos mayores de 10 mm. Acuñamiento anterior del cuerpo vertebral T12.
Impresión: Múltiples focos en vidrio esmerilado bilaterales, con patrón típico para COVID. Ateromatosis coronaria. Acuñamiento anterior del cuerpo vertebral T12.